Informe de TC de tórax

Antecedentes clínicos:
Sepsis de foco no precisado.

Hallazgos:
Tubo traqueal bien situado. Ascenso del hemidiafragma derecho. Atelectasia de condensación en ambos lóbulos inferiores, mayor derecha. Derrame pleural marginal derecho. Condensación en el segmento posterior del lóbulo superior derecho. No se observan nódulos pulmonares. Aorta torácica y arteria pulmonar de calibre conservado. Corazón de tamaño normal. No se observan adenopatías hiliares o mediastínicas. Trombo adherido al extremo del catéter venoso yugular y en el sitio de entrada. Pequeña burbuja aérea adyacente a la entrada del catéter. Sonda enteral avanzada abdomen. Estructura ósea sin lesiones destructivas o infiltrativas.

Impresión:
Atelectasia y condensación pulmonar bilateral mayor derecha. Leve derrame pleural bilateral. Trombosis en relación al catéter venoso central derecho.